HALLAZGOS:
Árbol traqueo-bronquial principal permeable. Engrosamiento bronquial difuso y secreciones mucosas traqueo bronquiales. No se observa imágenes de condensación. Pequeño nódulo pericisural derecho adosado de 3 mm (Imagen 160), con aspecto de linfonodo intrapulmonar. Retículo subpleural bilateral de predominio en bases pulmonares asociado a tenue opacidad en vidrio esmerilado y algunas bronquioloectasias por tracción en lóbulos inferiores. No se identifican elementos de panalización. Algunos pequeños nódulos centrolobulillares periféricos más abundantes en lóbulos superiores, segmentos superiores de ambos lóbulos inferiores y en regiones posteriores del lóbulo inferior derecho. Las imágenes descritas en radiografía previa impresionan correlacionarse con estas pequeños opacidades nodulares descritas. Leve enfisema paraseptal, de predominio en lóbulos superiores. Superficie pleural y pericardio sin alteraciones. Corazón de tamaño normal. Calcificaciones en vasos coronarios. Grandes vasos mediastínicos de calibre y trayecto conservados. Placas calcificadas aórticas y de vasos supraaórticos. No se observa linfonodos mediastínicos aumentados de tamaño. Disminución difusa de la densidad ósea. Esqueleto torácico sin lesiones traumáticas ni infiltrativas evidentes. En los segmentos visibles del abdomen se identifican pequeñas lesiones focales hepáticas hipodensas de hasta 9 mm que pueden corresponder a quistes.

IMPRESIÓN DIAGNÓSTICA:
Signos de enfermedad pulmonar intersticial difusa posiblemente relacionada al tabaco, sin elementos de fibrosis. Leve enfisema pulmonar. Ateromatosis calcificada aortocoronaria y de vasos supraaórticos.